Informe de TC de tórax
Hallazgos: Árbol traqueo-bronquial principal permeable. Opacidades en vidrio esmerilado peribroncovasculares en lóbulo medio y lingula. Dilatación bronquial en segmento basal posterior del LII con engrosamiento de sus paredes, asociado a escasos focos de relleno alveolar, nódulos centrolobulillares y vidrio esmerilado. Superficies pleurales sin alteraciones. Corazón de tamaño normal. Leve derrame pericárdico. Grandes vasos mediastínicos de trayecto y calibre normales. No se observan linfonodos mediastínicos aumentados de tamaño. Linfonodos paracardíacos levemente prominentes. Esqueleto torácico sin lesiones traumáticas ni infiltrativas evidentes.
Impresión diagnóstica: Focos de vidrio esmerilado y leve condensación bilateral de aspecto inflamatorio - Infeccioso. Leve derrame pericárdico. Sin hallazgos de diseminación en el tórax.